Informe de TC de tórax

Hallazgos:
Artefacto de movimiento respiratorio que limita parcialmente el estudio. Vía aérea principal permeable. Escasas secreciones traqueales. Leve dilatación bronquial, mayor hacia lóbulos inferiores y lóbulo medio. Traqueostomía bien situada. Persiste pérdida de la continuidad y de la morfología de la pared posterior de la tráquea superior conocida. Se ha resuelto en forma casi completa el neumomediastino y el neumoperitoneo, con persistencia de escasa cuantía de aire en el plano properitoneal, partes blandas de la pared tóraco-abdominal, región cervical posterior y escapular izquierda. No ha aparecido neumotórax. Persiste derrame pleural leve bilateral, mayor a izquierda, de discreta mayor cuantía. Compromiso pulmonar de similar extensión y densidad, sin cambios significativos de la distribución de las condensaciones. Lesión hidroaérea del lóbulo inferior izquierdo de menor tamaño que en estudio previo, mide aproximadamente 35 x 28 mm en ejes ortogonales (51 x 42 mm previo), actualmente con menor contenido aéreo y predominio del contenido líquido. Corazón de tamaño normal. No se ha agregado derrame pericárdico. Leve dilatación del tronco de la arteria pulmonar, mide 30 mm (33 mm previo). Restantes vasos del mediastino sin cambios. Ateromatosis aortocoronaria y de troncos supraaórticos. Catéteres centrales de inserción periféricos bilaterales con extremos distales en respectivas venas subclavias. Sonda enteral avanzada a duodeno. No se observa lesiones óseas de aspecto agresivo.

Impresión diagnóstica:
Control de lesión posterior de la pared traqueal proximal, con significativa regresión del neumomediastino, neumoperitoneo y properitoneo, así como del enfisema de partes blandas cérvico-tóraco-abdominales. Lesión hidroaérea del LII sugerente de neumatocele, de menor tamaño y predominio del contenido líquido. Severo compromiso parenquimatoso pulmonar bilateral, de similar extensión y densidad. Leve dilatación del tronco de la arteria pulmonar, de menor calibre respecto a examen previo. Derrame pleural bilateral leve, de discreta mayor cuantía. Resto sin variaciones significativas.